Tomografía computada de tórax
Hallazgos: Artefacto de movimiento que limita parcialmente estudio. Vía aérea principal permeable. Engrosamiento las paredes bronquiales de predominio en lóbulos inferiores. Atelectasias subsegmentarias de ambos lóbulos inferiores y lingular inferior. Opacidades en vidrio esmerilado y pequeños focos de condensación en segmentos posteriores de lóbulos inferiores. Área focal de panalización en la periferia del segmento lateral del lóbulo medio, de similar extensión. Nódulo calcificado apicoposterior izquierdo de 5 mm, benigno. Moderado derrame pleural derecho con signos de organización. Corazón de tamaño normal. Leve a moderado derrame pericárdico. Calcificaciones coronarias y en el plano valvular aórtico. Grandes vasos mediastínicos de calibre normal. Placas de ateroma cálcicas aórticas y supraaórticas. Adenopatía paratraqueal inferior derecha de 10 mm. Fractura por insuficiencia con acuñamiento anterior del cuerpo vertebral T12, y en menor medida T7 a T9. Secuelas de fractura costales bilaterales y esternales, sin cambios.
Impresión diagnóstica: Neumonía de lóbulos inferiores, con patrón indeterminado para COVID-19. Considerar neumonía aspirativa dentro del diagnóstico diferencial. Moderado derrame pleural derecho con signos de organización. Adenopatía paratraqueal de aspecto reactivo. Leve a moderado derrame pericárdico. Resto sin cambios significativos que consignar.